Tomografía computada de tórax
Antecedentes: Obs tromboembolismo pulmonar. Síndrome de hemoptoico.
Descripción de hallazgos: En el territorio vascular pulmonar no se observan defectos de llene que sugieran trombos. El tronco de la arteria pulmonar de calibre conservado, mide 27 mm. Corazón de tamaño normal. La relación VD - VI es menor de 1. No se identifican trombos intracavitarios. Aorta torácica trayecto y calibre normal. No se observan adenopatías mediastínicas. Linfonodos hiliares derechos aumentados de tamaño, menores de 10 mm. Tráquea y bronquios permeables. No se observan lesiones endobronquiales. Condensación con disminución de volumen en el lóbulo inferior derecho que compromete parte de los segmentos basales hacia posterior y en el segmento superior, rodeado de un tenue halo de vidrio esmerilado. Centralmente la condensación es de baja densidad. Bandas atelectásicas de la base izquierda. No se observan nódulos sospechosos. No se observa derrame pleural. Estructura ósea sin lesiones destructivas o infiltrativas.
Impresión diagnóstica: No se observan trombos en la circulación pulmonar en este control. Condensación basal derecha. Se sugiere controlar hasta resolución.